Informe de TC de tórax

Hallazgos:
Examen técnicamente adecuado, con buena opacificación de la arteria pulmonar y sus ramas. Defectos de lleno central compatibles con trombo en la arteria lobar superior derecha que se extiende hacia las ramas segmentarias para el segmento posterior del LSD y a las ramas del lóbulo medio. Tronco de la arteria pulmonar de 23 mm de diámetro. Cámaras cardiacas de tamaño conservado, con relación VD/VI < 1. Grandes vasos mediastínicos de calibre y trayectos habituales. No se observan linfonodos mediastínicos aumentados de tamaño. No hay derrame pericárdico. Derrame pleural bilateral leve a derecha y laminar a izquierda. Árbol traqueo-bronquial principal permeable. No se identifica imágenes de condensación ni nódulos pulmonares sospechosos mayores de 6 mm. Atelectasias segmentarías basal posterior derecha y subsegmentarias lingulares y en el segmento basal posterior izquierdo. Esqueleto torácico sin lesiones infiltrativas evidentes.

Impresión:
Tromboembolismo pulmonar agudo, sin evidencia de sobrecarga en VD. Derrame pleural bilateral leve a derecha y laminar a izquierda. Atelectasias basales posteriores.